TOMOGRAFÍA COMPUTADA DE TÓRAX
HALLAZGOS: Vía aérea principal permeable. Foco de relleno alveolar periféricos en el lóbulo inferior izquierdo y opacidades en vidrio esmerilado peribroncovasculares en el lóbulo inferior derecho. No se observa neumotórax. Derrame pleural laminar izquierdo. Grandes vasos mediastínicos de calibre y trayecto conservados. Linfonodos mediastínicos e hiliares de tamaño normal. Corazón de tamaño normal. Fractura segmentaria con pequeño fragmento intermedio en el cuerpo de la escápula a nivel de la fosa supraespinosa que se extiende al cuello y la cavidad glenoidea, con leve desplazamiento. Aumento de volumen de las partes blandas adyacentes al sitio de fractura.
IMPRESIÓN: Focos de relleno alveolar periférico y opacidades en vidrio esmerilado en los lóbulos inferiores, que pueden corresponder a focos contusos pulmonares. Derrame pleural laminar izquierdo. Fractura de escápula izquierda con compromiso articular.